Descripción de hallazgos: Árbol tráqueo-bronquial principal permeable. Pulmones bien insuflados, sin imágenes de condensación. Se observan en segmento apical del LSD 2 nódulos, de 2 y 3 mm y otro nódulo subpleural mixto de 11 mm. En el segmento ápico posterior de LSI, nódulo de 3 mm y otro en vidrio esmerilado de 7 mm, y en segmento basal lateral de 2 mm. No se observa derrame pleural. Grandes vasos mediastínicos de trayecto y calibre normal. Tronco de arteria pulmonar mide 23 mm. Corazón de tamaño normal. Se observan linfonodos aumentados de tamaño en grasa mediastínica precardiaca y uno en cadena mamaria izquierda. Dilatación de vía biliar intra y extrahepática de hasta 29 mm. Leve engrosamiento nodular de la glándula suprarrenal izquierda y quiste renal izquierdo de 64 mm.
Impresión: Nódulos pulmonares bilaterales de naturaleza indeterminada. Linfonodos paracardiacos y de cadena mamaria izquierda aumentados de tamaño.